TOMOGRAFÍA COMPUTADA DE TÓRAX
HALLAZGOS: Adecuada opacificación de arteria pulmonar y de sus ramas principales. Se identifican defectos de llene y leve dilatación en ramas arteriales segmentarias y subsegmentarias del pulmón derecho, que comprometen los segmentos anterior del lóbulo superior y basales anterior y posterior del lóbulo inferior. Tronco arterial pulmonar de calibre normal. Corazón de tamaño normal, con adecuada relación de las cámaras ventriculares. Pericardio fino, sin derrame Aorta torácica permeable y de calibre normal. Vía aérea central principal permeable. Tubo traqueal a 43mm de la carina. Múltiples focos de condensación y opacidades en vidrio esmerilado en todos los lóbulos pulmonares, algo más perifèricos en lóbulos superiores y más abundantes hacia el aspecto posterior de las bases. Adenopatía hiliar izquierda de 12 mm. No se aprecia derrame pleural. Esqueleto torácico sin lesiones agresivas. Vías venosas centrales subclavia derecha y yugular izquierda con extremo distal en vena cava superior.
IMPRESIÓN: Tromboembolismo pulmonar agudo de ramas segmentarias y subsegmentarias del pulmón derecho, sin signos de sobrecarga ventricular derecha. Foco de condensación y vidrio esmerilado multifocales, con patrón típico de neumonía Covid 19.